TC de tórax
Descripción de hallazgos: Examen técnicamente adecuado, con buena opacificación de la arteria pulmonar y sus ramas. No se observan defectos de llene en el árbol arterial pulmonar compatibles con trombos. Tronco de la arteria pulmonar de 23 mm de diámetro. Cámaras cardiacas de tamaño conservado, con relación VD/VI < 1. Arco aórtico elongado, con acodadura inmediatamente distal a la emergencia de la arteria subclavia izquierda y un aneurisma sacular de 18 mm, sin cambios con respecto a estudios previos. El resto de los grandes vasos mediastínicos sin alteraciones. No se observan linfonodos mediastínicos mayores de 10 mm. Leve derrame pleural bilateral, mayor que en examen previo. Pericardio sin alteraciones. Árbol traqueo-bronquial principal permeable. Se observa progresión del compromiso parenquimatoso pulmonar, actualmente con múltiples focos de condensación y algunas áreas de vidrio esmerilado bilaterales, distribución predominantemente periférica, que comprometen todos los lóbulos pulmonares con mayor compromiso hacia los lóbulos superiores. No han aparecido lesiones óseas de aspecto agresivo. Tubo traqueal con extremo distal a 33 mm de la carina y catéter venoso central derecha con extremo distal insinuado en aurícula derecha.
Impresión diagnóstica: Examen sin evidencias de tromboembolismo pulmonar. Neumonía multifocal con patrón sugerente de COVID-19, con mayor compromiso pulmonar con respecto estudio previo. Leve derrame pleural bilateral, mayor que en examen previo. Resto sin cambios significativos.